INFORME DE TC DE TÓRAX
DESCRIPCIÓN DE HALLAZGOS: Arbol traqueobronquial permeable. Grandes vasos mediastínicos de trayecto y calibre normal. Opacidad en vidrio esmerilado de 10 mm (imagen 87) en el lóbulo medio. Nódulo pulmonar calcificado en segmento lateral de lóbulo inferior derecho (imagen 92) Linfonodos calcificados hiliares derechos. No se observa derrame pleural. Corazón de tamaño normal. Pericardio fino.
IMPRESIÓN DIAGNÓSTICA: Opacidad focal en vidrio esmerilado en el lóbulo medio de naturaleza indeterminada. Se sugiere controlar en 3 meses.